Informe de TC de tórax

Hallazgos:
Cambios postquirúrgicos en región cervical inferior caracterizada por aumento de volumen, edema tisular, clips cutáneos y presencia de drenajes, sin colecciones ni enfisema. Tiroides edematosa y atrófica. Caudal al lóbulo izquierdo del tiroides se observa una imagen parcialmente delimitada con densidad de partes blandas de 17 mm adyacente a un clip metálico (imagen 33), probablemente pequeña colección líquida postquirúrgica . Adenopatías paratraqueales derechas y subcarinales y en el hilio pulmonar derecho de hasta 12 mm no confluentes. La vena cava superior presenta una zona de estenosis crítica a nivel de la confluencia de los troncos venosos, con calcificaciones, y a este nivel se encuentra la punta del catéter venoso yugular derecho, inmediatamente distal a esta el cayado de la vena ácigos es prominente, y la cava superior presenta buena representación con buen calibre en unión cavo atrial. Ausencia segmentaria de la representación de la vena subclavia derecha por trombosis antigua no recanalizada y yugular izquierda, así como estenosis severa del tronco venoso izquierdo. Abundantes colaterales venosas mediastínicas y en la pared torácica y abdominal. Aorta torácica de calibre normal con calcificación ateromatosa parietal. Arteria pulmonar de calibre conservado. Calcificación ateromatosa de arterias coronarias. Corazón de tamaño normal. Derrame pleural bilateral de leve cuantía, leve derrame pericárdico. Tráquea y grandes bronquios permeables, pulmones poco insuflados con extensa atelectasia subsegmentarias de lóbulos inferiores, lóbulo medio, língula. Alteración difusa del esqueleto consistente con antecedente de hiperparatiroidismo.

Impresión:
Cambios postquirúrgicos de región cervical inferior e inlet torácico. Adenopatías mediastínicas. Trombosis antigua no recanalizada de la vena subclavia derecha, vena yugular izquierda, estenosis del tronco venoso izquierdo y estenosis crítica de la vena cava superior. Atelectasias bibasales.